TOMOGRAFÍA COMPUTADA DE TÓRAX

HALLAZGOS:
Árbol traqueo-bronquial principal permeable. Pequeños traqueoceles posterolaterales. Pulmones sin imágenes de condensación. Dos opacidades nodulares subsólidas de 6 mm en los segmentos basal lateral del lóbulo inferior derecho (imagen 188) y basal posterior del lóbulo inferior izquierdo (imagen 219). Atelectasias subsegmentarias en el lóbulo medio, língula y atelectasia parcial del segmento basal medial del LID. Mínimo enfisema centrolobulillar. Superficies pleurales y pericárdica sin alteraciones. Corazón levemente aumentado de tamaño a expensas de la aurícula derecha. Aorta elongada. Resto de los grandes vasos mediastínicos de trayecto y calibre normales, sin formaciones aneurismáticas, trombos ni flap de disección. Ateromatosis coronaria. No se observa linfonodos mediastínicos aumentados de tamaño. Esqueleto torácico sin lesiones traumáticas ni infiltrativas evidentes. Tiroides difusamente aumentada de tamaño con algunos pequeños nódulos hipodensos en su espesor, y parte del lóbulo izquierdo insinuado en el tórax. Hernia hiatal con ascenso del fondo y parte del cuerpo gástrico al tórax. Quistes renales bilaterales de aspecto simple.

IMPRESIÓN:
Nódulos pulmonares subsólidos en lóbulos inferiores, de naturaleza indeterminada. Hernia hiatal. Mínimo enfisema pulmonar. Cardiomegalia leve. Ateromatosis coronaria. Bocio nodular.